HALLAZGOS: Vía aérea principal permeable, secreciones traqueales. Engrosamiento difuso de las paredes bronquiales. Nuevos focos de vidrio esmerilado parcheado peribroncovascular y condensaciones en el lóbulo superior izquierdo, especialmente en la língula, posiblemente de origen inflamatorio - Infeccioso. Leve disminución de tamaño de los abscesos periféricos del lóbulo medio, p.ej. el mayor disminuyó de 26 a 23 mm, persiste contenido líquido - aéreo. Leve derrame pleural izquierdo y moderado a derecha, mayor que en examen previo. Engrosamiento y realce pleural a derecha, hasta 15 mm de espesor, sin cambios. Dos tubos de drenaje derechos sin cambios de posición, el craneal intraparenquimatoso en el lóbulo inferior y el caudal en el espacio pleural posterior del segmento superior del lóbulo inferior. No se observa neumotórax. Grandes vasos mediastínicos permeables. Catéter central periférico izquierdo con extremo distal en vena cava superior. Corazón de tamaño normal, no se observa derrame pericárdico. Sonda enteral avanzada a estómago. No se observa adenopatías. Secuelas de fracturas costales bilaterales. El resto del examen sin nuevos hallazgos que consignar.